TC de tórax

Descripción de hallazgos:
Árbol traqueo-bronquial principal permeable. Múltiples focos de condensación en los segmentos apicales de ambos lóbulos, en los segmentos posterior del lóbulo superior derecho y el basal posterior del lóbulo inferior derecho, asociado a nódulos centrolobulillares de distribución en árbol en brote. En el pulmón izquierdo se identifican otros dos focos de condensación en el segmento superior y basal posterior del lóbulo inferior. Nódulo de 3 mm en el segmento antero basal del LID. Superficies pleurales y pericardio sin alteraciones. Corazón de tamaño normal. Grandes vasos mediastínicos de trayecto y diàmetro normales. No se observan linfonodos mediastínicos aumentados de tamaño.

Impresión:
Múltiples focos de relleno alveolar bilaterales, asociado a nódulos centrolobulillares de distribución árbol en brote, que impresiona estar en el contexto de un cuadro infllmatorio-infeccioso. Correlacionar con antecedentes clínicos. Pequeño nódulo pulmonar derecho.